Informe de TC de tórax
Hallazgos: Árbol traqueo-bronquial principal permeable. No se identifican imágenes de condensación ni nódulos pulmonares mayores de 5 mm. Extensas opacidades parenquimatosas en vidrio esmerilado bilaterales, de predominio central, algo mayores a izquierda. Imagen cavitada apical izquierda asociada a leve engrosamiento pleural. Superficies pleurales y pericardio sin alteraciones. Corazón de tamaño normal. Grandes vasos mediastínicos de trayecto y calibre normales. Adenopatías mediastínicas paratraqueales y paraórticas de hasta 12 mm. Esqueleto torácico sin lesiones.
Impresión diagnóstica: Extensas opacidades en vidrio esmerilado bilaterales, de probable origen inflamatorio infeccioso. Considerar entre las etiologías posibles infección por germen oportunist (P Jirovecii). Adenopatías mediastínicas.